Tomografía computada de tórax
Hallazgos: Árbol traqueo-bronquial principal permeable. Nódulos pulmonares de igual número y tamaño respecto a examen previo. El mayor en el segmento lateral del lóbulo medio de 4mm (imagen 65). Nódulo de 10 mm. endoluminal en bronquio subsegmentario anterior del lóbulo superior izquierdo con dilatación e impactación mucosa bronquial hacia distal, sin cambios. Atelectasia subsegmentaria en el lóbulo inferior izquierdo. Enfisema centro lobulillar leve, sin cambios. Superficies pleurales y pericardio sin alteraciones. Corazón de tamaño normal. Grandes vasos mediastínicos de calibre y trayecto habitual. Extensas placas parcialmente calcificadas en aorta, troncos supraaórticos y coronarias. Placas de superficie irregular en el arco, y segmento descendente. No se observan linfonodos hiliares ni mediastínicos mayores a 10 mm. Esqueleto torácico sin lesiones destructivas.
Impresión: Nódulos pulmonares sin variación respecto a estudio previo. Nódulo endobronquial y broncocele secundario del lóbulo superior izquierdo , estables. Acentuada ateromatosis aórtica, y coronaria.